TC de tórax
Hallazgos: Árbol traqueo-bronquial permeable. Opacidades lineales irregulares subpleurales, peribroncovasculares, retículo intralobulillar y vidrio esmerilado bilateral, asociado a bronquiectasias y bronquiolectasias por tracción, Escasa panalización. Sin gradiente céfalo caudal. Quistes aislados en segmento posterior de lóbulo inferior derecho y segmento ántero-medial del lóbulo inferior izquierdo. Superficies pleurales sin alteraciones. Aorta de trayecto y calibre normal. Aumento de calibre del tronco de la arteria pulmonar, mide 37 mm. Corazón de tamaño normal. Leve derrame pericárdico. En relación al LSI se observa una vena anómala que drena en el tronco venoso braquiocefálico. Se observan linfonodos mediastínicos levemente aumentados de tamaño. Glándula tiroidea disminuida de volumen. Hemangioma de vertebra L1. Clips quirúrgicos de colecistectomía.
Impresión: Enfermedad intersticial pulmonar difusa fibrosa asociada a colagenopatía. El patrón radiológico es sugerente de NSIP fibrosa. Signos de drenaje venoso anómalo del LSI. Aumento de calibre del tronco de la arteria pulmonar que impresiona en el contexto de hipertensión pulmonar.